Antecedentes clínicos de Ca de mama y Ca cérvico-uterino en etapificación. Tráquea y bronquios de calibre normal, permeables. No se identifican lesiones nodulares pulmonares ni áreas de condensación. Granuloma calcificado de 2 mm del lóbulo inferior derecho. No hay evidencia derrame pleural. Corazón de tamaño normal. Arteria pulmonar de calibre normal. Aorta de calibre y trayecto normales. Vena cava superior y tronco vasculares supraaórticos de calibre normales. No se identifican adenopatías mediastínicas ni axilares izquierdas. Numerosas adenopatías axilares derechas de hasta 36 mm . Adenopatías retropectorales de 10 mm y supraclaviculares medial y lateral de 8mm. Adenopatías cervicales bajas de 8 mm a derecha. Nódulo vascularizado de 34 mm de espesor mamario derecho. Engrosamiento del plano cutáneo mamario. No se identifican lesiones óseas destructivas evidentes. Lesiones líticas de aspecto no agresivo en ambas cabezas humerales. Lesión hipodensa de 4 mm en el espesor del lóbulo hepático derecho visible no caracterizable en presente estudio.

Impresión:
Control Ca de mama derecho. Nódulo mamario derecho asociado a engrosamiento cutáneo ipsilateral que corresponde a Tu de acuerdo a antecedentes clínicos. Adenopatías axilares derechas, retropectorales, supraclaviculares y en grupos cervicales bajos a derecha